Tomografía computada de tórax

Hallazgos:
Árbol tráqueo-bronquial principal permeable. Pulmones bien insuflados, sin imágenes de condensación. Tenues pequeños nódulos centrolobulillares de los ápices pulmonares. Nódulo sólido de 7 mm del segmento anterior del LID. Opacidad nodular de 5 mm del segmento basal lateral del LID. No se observa derrame pleural ni neumotórax. Pequeños engrosamientos focales pleurales bilaterales simétricos, en relación a lóbulos superiores, inespecíficos. No se observa linfonodos mediastínicos aumentados de tamaño. Linfonodos hiliares izquierdos levemente aumentados de tamaño. Grandes vasos mediastínicos de trayecto y calibre normal. Corazón de tamaño normal, sin derrame pericárdico.

Impresión diagnóstica:
Nódulos pulmonares derechos de naturaleza indeterminada. Linfonodos hiliares izquierdos levemente aumentados de tamaño. Se sugiere controlar.